Tomografía computada de tórax

Descripción de hallazgos:
Árbol traqueo-bronquial principal permeables. Masa de 61 x 42 mm, de bordes espiculados, con realce heterogéneo localizada en la región central del lóbulo medio, comprometiendo el bronquio segmentario lateral. dicha masa se continúa con un engrosamiento mal delimitado del conectivo peribroncovascular en el hilio pulmonar derecho. Nódulos de 11 mm y 13 mm de diámetro en lóbulo inferior derecho (imagen 220, 288). Nódulo de 7 mm en lóbulo superior izquierdo (imagen 262). Otros nódulos de menor tamaño en ambos campos. Extensas opacidades nodulares finas, engrosamiento de los septos y del intersticio peribroncovascular comprometiendo el campo pulmonar derecho de predominio en el lóbulo inferior con aspecto de linfangitis. Moderado enfisema pulmonar. Linfadenopatías hiliares a derecha de hasta 20 mm . Adenopatías mediastínicas paratraqueal y subcarinal, mal delimitadas de aspecto infiltrativo. Derrame pleural derecho leve , sin evidencia de encapsulamiento. Corazón de tamaño normal. Pericardio sin alteraciones. Grandes vasos mediastínicos de trayecto y calibre normales. Calcificaciones coronarias, a nivel de la válvula aórtica, aorta y vasos supraaórticos. Esqueleto torácico sin lesiones traumáticas ni infiltrativas evidentes. Tiroides aumentada de tamaño de aspecto heterogéneo y nódulos de predominio derecho, con extensión hacia mediastino superior.

Impresión:
Neoplasia broncogénica del lóbulo medio. Nódulos pulmonares bilaterales sospechosos de localizaciones secundarias. Signos de linfangitis en el campo pulmonar derecho, leve derrame pleural. Adenopatías infiltrativas del hilio pulmonar derecho y mediastino. Moderado enfisema pulmonar. Ateromatosis calcificada coronaria, aórtica y supraaórtica. Bocio intratorácico.